TC de tórax
Descripción de hallazgos: En el territorio vascular pulmonar no se observan defectos de llene que sugieran tromboembolismo. El tronco de la arteria pulmonar principal mide 28 mm. Corazón aumentado de tamaño a expensas de las cavidades izquierdas. Leve derrame pericárdico. Ateroesclerosis aórtica moderada en el cayado y aorta descendente con ulceras profundas y leve dilatación focal en el cayado. Leve a moderado derrame pleural bilateral. Engrosamiento bronquial bilateral y algunos septos engrosados en las regiones basales. Leve condensación subpleural asociada al derrame. Reflujo en la vena cava inferior hacia las venas hepáticas. Nódulos tiroideos izquierdos.
Impresión: Sin hallazgos de tromboembolismo pulmonar. Hallazgos sugerentes de congestión vascular pulmonar. Leve derrame pleural bilateral. Leve derrame pericárdico.